TC de tórax
Descripción de hallazgos: Tráquea y bronquios principales permeables. Aspecto arrosariado de los bronquios centrales y leve dilatación cilíndrica en los lóbulos inferiores. Se observa retículo intralobulillar de predominio en zonas posteriores pulmonares, asociado a bronquioloectasias por tracción, de predominio a derecha. Sin gradiente apicobasal. No se observa panal ni imágenes de condensación. Granulomas calcificados bilaterales. Nódulo de 4 mm adyacente de su edad menor (imagen 60). Nódulo de 5 mm en el lóbulo medio (imagen 82). Superficies pleurales y pericardio sin alteraciones. Corazón aumentado de tamaño. Aumento del calibre del tronco de la arteria pulmonar que mide hasta 35 mm de diámetro. Ateromatosis cálcica aorto-coronaria. No se observa linfonodos mediastínicos aumentados de tamaño. Signos de espondilosis dorsal multisegmentaria. Acuñamiento de plataforma superior del cuerpo vertebral de la L1
Impresión: Enfermedad pulmonar intersticial difusa con elementos de fibrosis. Leves bronquiectasias basales Pequeños nódulos pulmonares derechos de naturaleza indeterminada. Cardiomegalia. Aumento de calibre de la arteria pulmonar que puede estar en el contexto de hipertensión pulmonar. Ateromatosis cálcica aortocoronaria. Acuñamiento vertebral de L1